TC de tórax
Hallazgos: Árbol traqueo-bronquial principal permeable. Catéter yugular derecho con extremo distal en vena cava superior. Atelectasias subsegmentarias basales izquierda No se observa foco de condensación ni nódulos mayores a 4 mm No se observa derrame pleural ni neumotórax Corazón aumentado de tamaño a expensas de auriculas. Pericardio fino. Ateromatosis cálcica en el cayado aórtico, aorta descendente, ramas principales y coronarias, tenues calcificaciones en válvula aortica Grandes vasos mediastínicos de trayecto normal. Aorta ascendente mide 44 mm en su eje axial, tronco arterial pulmonar 31 mm en el mismo eje. No se observan linfonodos mediastínicos aumentados de tamaño. Esqueleto torácico sin lesiones traumáticas ni infiltrativas evidentes. Hernia de Bochdalek con contenido adiposo a derecha.
Impresión diagnóstica: Sin hallazgos sugerentes de un proceso infeccioso en el tórax Dilatación de aorta ascendente y tronco arterial pulmonar Cardiomegalia Ateromatosis aorto-coronaria